TOMOGRAFÍA COMPUTADA DE TÓRAX

HALLAZGOS:
Neutropenia febril, sospecha de foco pulmonar, síndrome linfoproliferativo en estudio, esplenomegalia severa. No se cuenta con exámenes previos. Hemos. Vía aérea principal permeable. No se observa focos de condensación ni nódulos pulmonares sospechosos, sólo pequeños nódulos calcificados bilaterales, benignos. Tampoco se identifica derrame pleural. Grandes vasos mediastínicos permeables y de calibre conservado. Corazón de tamaño normal, no se observa derrame pericárdico. Tampoco se identificaron adenopatías en el tórax. Sin lesiones óseas de carácter agresivo.

IMPRESIÓN:
Sin hallazgos significativos.